TOMOGRAFÍA COMPUTADA DE TÓRAX
HALLAZGOS: Árbol traqueo-bronquial principal permeable. No se observa imágenes de condensación, pequeño nódulo de 4 mm en el segmento medial del lóbulo medio (imagen 211). Superficies pleurales y pericardio sin alteraciones. Corazón leve dilatación apical del VI. Grandes vasos mediastínicos de trayecto y calibre normales. Menor calibre de la vena yugular interna izquierda, que puede reflejar trombosis crónica. No se observa linfonodos mediastínicos aumentados de tamaño. Varios linfonodos cervicales, supraclaviculares, pectorales y axilares bilaterales, que han perdido su hilio graso y con morfología redondeada, de hasta 13 mm. Esqueleto torácico sin lesiones de aspecto agresivo. Espondilosis dorsal.
IMPRESIÓN: Adenopatías cervicales, pectorales y axilares bilaterales. Pequeño nódulo pulmonar derecho, indeterminado. Menor calibre la vena yugular interna izquierda que puede reflejar trombosis crónica.